Hallazgos: Árbol traqueo-bronquial principal permeable. Pulmones adecuadamente insuflados. Foco de condensación en el segmento basal posterior izquierdo. Bandas atelectasicas subsegmentarias basales bilaterales, mayores a izquierda. No se observan nódulos mayores a 4 mm. Superficies pleurales y pericardio sin alteraciones. Corazón de tamaño normal. Grandes vasos mediastínicos de trayecto y calibre normales. No se observan linfonodos mediastínicos aumentados de tamaño. Esqueleto torácico sin lesiones.
Impresión diagnóstica: Foco de condensación basal posterior izquierdo compatible con proceso infeccioso en evolución. Bandas atelectasicas subsegmentarias basales bilaterales, mayores a izquierda.